TC de tórax
Descripción de hallazgos: Vía aérea central permeable. Nódulo sólido en el lóbulo superior izquierdo, contactando la pleura mediastínica, el que mide 12 mm (imagen 101). Corazón y vasos mediastino de calibre y trayecto normal, no hay adenopatías mediastínicas. Superficies pleurales, pericardio sin alteraciones. No observo lesión ósea destructiva torácica.
Impresión diagnóstica: Nódulo pulmonar, por su tamaño es sospechoso de lesión neoplásica.